Hallazgos:
Vía aérea principal permeable. No se observa condensación. Nódulo pulmonar sólido de 5 mm en el lóbulo medio (imagen 213), sin cambios. No se observa otros nódulos pulmonares. Superficies pleurales y pericardio sin alteraciones. Grandes vasos del mediastino permeables y de calibre normal. Corazón de tamaño normal. Linfonodos mediastínicos menores de 10 mm. No se observa lesiones óseas destructivas ni infiltrativas en esqueleto torácico.

Impresión:
Pequeño nódulo pulmonar del lóbulo medio, sin cambios respecto a estudio previo.